Tomografía computada de tórax
Hallazgos: Adecuado contraste de arteria pulmonar y ramas segmentarias. Defectos de llene y dilatación de las ramas arteriales para los segmentos basales de ambos lóbulos inferiores, compatibles con trombos. Arteria pulmonar de calibre normal, mide 21 mm a nivel del tronco. Cámaras cardiacas de tamaño normal, sin desviación de septo y con relación VD/VI menor a 1. Aorta de trayecto y calibre normales. Árbol tráqueo-bronquial principal permeable. Opacidades parenquimatosas de base pleural en el segmento basal posterior del lóbulo inferior derecho. No se observa derrame pleural ni neumotórax. No se observa linfonodos mediastínicos aumentados de tamaño.
Impresión diagnóstica: Tromboembolismo pulmonar multisegmentario según lo descrito, sin signos de sobrecarga ventricular derecha, asociado a opacidades pulmonares basales derechas que pueden corresponder a áreas de infarto pulmonar o focos de hemorragia. NOTA: se avisa a equipo tratante.